Tomografía computada de tórax

Hallazgos:
Reservorio de quimioterapia en región pectoral izquierda con catéter subclavio ipsilateral, con extremo distal en vena cava superior. Árbol traqueo-bronquial principal permeable. No se identifican imágenes de condensación ni nódulos pulmonares de aspecto sospechoso. Banda atelectásica subsegmentaria del segmento medial del lóbulo medio en relación al ángulo cardiofrénico anterior derecho, sin cambios. Superficies pleurales y pericardio sin alteraciones. Corazón de tamaño normal. Grandes vasos mediastínicos de trayecto y calibre normales. Mínimas placas ateromatosas calcificadas aórticas. No se observan linfonodos mediastínicos ni axilares aumentados de tamaño. Pequeños linfonodos epipericárdicos derechos de hasta 3 mm, sin cambios respecto al estudio previo. Esqueleto torácico sin lesiones de aspecto destructivo infiltrativo evidentes. Cambios degenerativos de la columna dorsal. Hemangioma en cuerpo vertebral de T4. Nódulos tiroideos bilaterales hipodensos de hasta 10 mm.

Impresión:
Control de cáncer de endometrio, sin signos de diseminación torácica de primario conocido. Mínima ateromatosis calcificada aórtica. Nódulos tiroideos bilaterales.